Informe de TC de tórax

Descripción de hallazgos:
Examen limitado por artefacto de movimiento. Realizado en espiración. Árbol traqueo-bronquial principal permeable. Pulmones hipoinsuflados, sin imágenes de condensación. Bandas atelectásicas subsegmentarias en ambos lóbulos inferiores. Superficies pleurales y pericardio sin alteraciones. Corazón de tamaño normal. Calcificación del anillo mitral. Grandes vasos mediastínicos de trayecto normal. Aumento del diámetro del tronco de la arteria pulmonar, mide 35 mm. Pequeñas placas de ateroma calcificadas en la raíz y arco aórtico y en arterias coronarias. No se observan linfonodos mediastínicos aumentados de tamaño.. No se observan linfonodos mediastínicos aumentados de tamaño. Linfonodos hiliares izquierdos calcificados. Esqueleto torácico sin lesiones infiltrativas evidentes. Secuelas de fracturas costales derechas. Pequeño nódulo hipodenso tiroideo derecho de 4 mm de diámetro.

Impresión diagnóstica:
Examen parcialmente limitado por artefacto de movimiento. Bandas parenquimatosas atelectásicas en regiones posteriores de ambos lóbulos inferiores. Aumento del calibre de la arteria pulmonar, sugerente de hipertensión pulmonar. Ateromatosis aórtica y en arterias coronarias.